Informe de TC de tórax

Hallazgos:
Examen técnicamente adecuado, con buena opacificación de la arteria pulmonar y sus ramas. No se observan defectos de llene en el árbol arterial pulmonar compatibles con trombos. Tronco de la arteria pulmonar de 32 mm de diámetro. Ateromatosis parcialmente calcificada aórtica, coronaria y de vasos supraaórticos. Dilatación de las venas cava superior e inferior y venas hepáticas. Aumento de tamaño de ambas aurículas. Relación VD/VI < 1. No se observa derrame pericárdico. Adenopatías paratraqueales inferiores bilaterales, subcarinales y subaórtica de hasta 16 mm. Vía aérea central permeable. Vidrio esmerilado parcheado bilateral, asociado a engrosamiento del intersticio axial y septal liso. Nódulo sólido de 5 mm (imagen 102) en segmento anterior del LSD. Derrame pleural bilateral de moderada cuantía a derecha y laminar a izquierda. Esqueleto torácico sin lesiones de aspecto agresivo. Aumento de tamaño de la tiroides con nódulos parcialmente calcificados de hasta 13 mm. Hígado de contornos nodulares e hipertrofia del caudado. Imagen nodular densa renal izquierda de 12 mm. Edema difuso de partes blandas.

Impresión:
Examen sin evidencias de tromboembolismo pulmonar. Signos de edema pulmonar. Derrame pleural bilateral de moderada cuantía a derecha y laminar a izquierda. Adenopatías mediastinicas. Ateromatosis extensa aortica, de vasos supraaórticos y arterias coronarias. Bocio multinodular.